TC de tórax
Descripción de hallazgos: Falla hepática fulminante, neumonía, Obs TBC. No se cuenta con exámenes previos. Hallazgos. Acentuado artefacto de movimiento respiratorio. Vía aérea principal permeable, con secreciones en la tráquea. Condensación - atelectasia completa del lóbulo inferior izquierdo y de gran parte del lóbulo superior izquierdo. Otros focos de condensación más pequeños periféricos en el segmento basal posterior del lóbulo inferior derecho y en el segmento basal anterior del mismo lóbulo. No se observa derrame pleural. Grandes vasos mediastínicos permeables. Corazón de tamaño aumentado, a expensas del VI. No se observa derrame pericárdico. Linfonodos mediastínicos de tamaño normal. Sin lesiones óseas de carácter destructivo.